Informe de TC de tórax
Descripción de hallazgos: Árbol traqueo-bronquial principal permeable. No se observa imágenes de condensación. Granuloma calcificado de 3 mm en el segmento apicoposterior, sin variación a estudio previo. Finas calcificaciones pleurales apicales bilaterales, inespecíficas, sin cambios. No se observa derrame pleural. Pericardio sin alteraciones. Corazón de tamaño normal. Grandes vasos mediastínicos de calibre normal. Vena cava superior izquierda persistente drenando en el seno coronario. No se identifica vena braquiocefálica izquierda. No se observa linfonodos mediastínicos aumentados de tamaño. Imagen esclerótica en borde posterior de platillo inferior de 11° vertebra torácica, sin cambios con estudio previo. No se observa lesiones óseas traumáticas ni destructivas. Cambios quirúrgicos en el esófago distal.
Impresión diagnóstica: Examen sin evidencias de diseminación de primario conocido.